Tomografía computada de tórax
Descripción de hallazgos: Vía aérea principal permeable. Gran divertículo traqueal posterolateral derecho, sin signos de complicación. Extenso vidrio esmerilado bilateral de predominio periférico en los lóbulos superiores y lóbulo medio, que además compromete casi la totalidad de los lóbulos inferiores, en estos se acompaña de engrosamiento septal, constituyendo un patrón en empedrado y de algunos focos de condensación pequeños periféricos bibasales. Dilatación bronquial y algunas bandas parenquimatosas retráctiles en el lóbulo superior izquierdo, de aspecto cicatricial. Pequeños nódulos calcificados pulmonares bilaterales, benignos. No se observa neumotórax. Grandes vasos mediastínicos de calibre normal, escasas calcificaciones parietales aórticas. Corazón de tamaño normal, no se observa derrame pericárdico. Adenopatías hiliares izquierdas, subcarinales y del ligamento pulmonar izquierdo de hasta 14 mm. Líquido pleural laminar bilateral. No se observan lesiones óseas de carácter agresivo. Tornillos en cabeza humeral derecha. Cálculos calcificados en el lumen vesicular.
Impresión diagnóstica: Extensa neumonía multifocal con patrón altamente sugerente de covid 19. Adenopatías mediastínicas e hiliares izquierdas. Ateromatosis aórtica. Derrame pleural laminar bilateral. Colelitiasis.